Informe de TC de tórax

Hallazgos:
Vía aérea central permeable. No se observan focos de condensación. Nódulo en vidrio esmerilado de 5 mm en lóbulo superior izquierdo (imagen 82), sin cambios. Nódulo en vidrio esmerilado de 11 mm en el segmento apical del lóbulo superior derecho (Imagen 103). Quiste pulmonar de 8 mm en el lóbulo inferior izquierdo, sin cambios. No se observa derrame pleural. Corazón de tamaño normal. No se identifica derrame pericárdico. Grandes vasos mediastínicos de calibre conservado. Ateromatosis aórtica y de troncos arteriales supraórticos. No se observan linfonodos mediastínicos aumentado de tamaño. Esqueleto torácico sin lesiones de aspecto agresivo. Cambios degenerativos en columna dorsal.

Impresión:
Nódulos en vidrio esmerilado de indeterminada, se sugiere controlar en 6 a 12 meses. Ateromatosis aórtica y supraórtica.